TC DE TÓRAX
DESCRIPCIÓN DE HALLAZGOS: Árbol tráqueo-bronquial principal permeable, con disminución del calibre de la tráquea a la altura de la segunda articulación esterno-costal, debido a compresión extrínseca por la glándula tiroides aumentada de tamaño, con nódulos hipodensos bilaterales y calcificaciones, con el lóbulo tiroideo derecho llegando al mediastino a nivel de la confluencia de los troncos venosos braquiocefálicos. Pulmones sin imágenes de condensación ni nódulos sospechosos. Leve enfisema pulmonar centrolobulillar. Superficies pleurales y pericardio sin alteraciones. Corazón de tamaño normal. Grandes vasos mediastínicos de trayecto normal. Leve dilatación del tronco de la arteria pulmonar, que mide 31 mm. Calcificaciones parietales aórticas, de vasos supraaórticos y arterias coronarias. Calcificaciones en el anillo valvular aórtico. No se observa linfonodos mediastínicos aumentados de tamaño. Esqueleto torácico sin lesiones. Espondilosis dorsal multisegmentaria. Hernia hiatal por deslizamiento, con ascenso del fondo gástrico al tórax.
IMPRESIÓN: Bocio nodular intratorácico, con compresión traqueal asociada. Ateromatosis aortica, coronaria y de vasos supraaórticos. Hernia hiatal. Leve enfisema pulmonar.